Hallazgos: Tráquea y bronquios fuentes permeables. Grandes vasos mediastínicos de calibre y trayecto conservado. Pulmones bien insuflados. El nódulo adyacente a la cisura mayor descrito en examen previo en segmento superior del lóbulo inferior derecho permanece sin cambios. Se han hecho evidentes en el segmento lateral del lóbulo medio dos pequeños nódulos en vidrio esmerilado de aproximadamente 3 y 5 mm sin cambios significativos con respecto a estudio anterior. No se observa derrame pleural ni neumotórax. Corazón de tamaño conservado. No se observan linfonodos mayores de 10 mm aumentados de tamaño. En cortes abdominales altos destaca dos lesiones de 4 y 14 mm en segmento IV A y VIII del hígado con características de quistes hepáticos. Dilatación de esófago y estómago con contenido líquido, pared fina.
Impresión diagnóstica: Nódulos pulmonares descritos estables en tamaño.